TC DE TÓRAX
DESCRIPCIÓN DE HALLAZGOS: Arbol traqueo bronquial principal permeable. Parénquima pulmonar sin imágenes de condensación ni nódulos. No se observan linfonodos mediastínicos aumentados de tamaño. Corazón de tamaño normal. pericardio sin alteraciones. Grandes vasos mediastínicos de trayecto y calibre normales. No se observa derrame pleural. Esqueleto torácico sin lesiones destructivas.
IMPRESIÓN DIAGNÓSTICA: Examen sin hallazgos patológicos.